Tomografía computada de tórax

Hallazgos:
Árbol traqueobronquial principal permeable. Neumotórax izquierdo de leve cuantía. Tubo de pleurostomia con extremo distal apical izquierdo. Reexpansión pulmonar izquierda significativa en comparación a estudio previo. Se observa imágenes quísticas menores de 1 cm en ápice izquierdo. Pulmón derecho adecuadamente insuflado. Bullas en segmento apical del lóbulo superior derecho de hasta 13 mm de diámetro. No se observa imágenes de condensación, ni nódulos sospechosos. No se observa derrame pleural. Corazón de tamaño normal. Pericardio sin alteraciones. Grandes vasos mediastinicos de calibre y trayecto conservados. No se observa linfonodos mediastinicos aumentados de tamaño. Esqueleto torácico sin lesiones traumáticas ni infiltrativas evidentes. Discreto enfisema de partes blandas en región lateral izquierda del hemitórax.

Impresión diagnóstica:
Neumotórax izquierdo de leve cuantía. Tubo pleural bien posicionado. Bullas apicales bilaterales.